Hallazgos: Árbol traqueo-bronquial principal permeable. No se observa focos de condensación ni nódulos sospechosos. Superficies pleurales y pericardio sin alteraciones. Atelectasia subsegmentaria basal derecha. Corazón de tamaño normal. Grandes vasos mediastínicos de trayecto y calibre normales. No se observa linfonodos mediastínicos aumentados de tamaño. Tejido tímico en mediastino anterior, posiblemente por hiperplasia. Esqueleto torácico sin evidencia de lesiones traumáticas ni destructivas. Reservorio de quimioterapia en región pectoral anterior derecha, conectado a catéter con extremo distal en vena cava superior.
Impresión diagnóstica: Examen sin signos de diseminación de primario conocido en el tórax.